Informe de TC de tórax

Hallazgos:
Árbol traqueo-bronquial principal permeable. Las condensaciones de ambos lóbulos inferiores y periferia de LSI, han disminuido de densidad y tamaño, persistiendo vidrio esmerilado en las áreas donde previamente existía consolidación. Persisten focos parcheados de vidrio esmerilado, los de mayor tamaño en el segmento apical del LSD y en la língula, de similar extensión. Han aparecido nuevos focos de consolidación (patrón migratorio) en el segmento posterior del LSD y en el segmentos superior de la língula, este último, con algunas pequeñas imágenes nodulares satélites. Moderado enfisema centrolobulillar, sin cambios. No se observa derrame pleural ni pericárdico. Corazón y grandes vasos sin variaciones. No se observan linfonodos mediastínicos aumentados de tamaño. Resto sin cambios.

Impresión:
Control de neumonía organizada con regresión parcial de los focos de condensación presentes en estudio previo. Aparición de otros focos de condensación en lóbulos superiores. No se observan hallazgos sospechosos de una masa pulmonar.